INFORME DE TC DE TÓRAX
HALLAZGOS: Vía aérea principal permeable. No se observa focos de condensación. Persisten dos pequeños nódulos de 3 mm en el segmento lateral del lóbulo medio y basal lateral del lóbulo inferior izquierdo (imágenes 134 y 205), sin variaciones significativas de tamaño. Pequeño nódulo subsólido de 4mm en el segmento lateral del lóbulo medio, sin cambios respecto a imagen previa (imagen 146). No se observa derrame pleural. Pericardio sin lesiones. Grandes vasos mediastínicos permeables. Corazón de tamaño normal. Linfonodos mediastínicos normales. No se observa adenopatías axilares. Reservorio subcutáneo o pectoral izquierdo con catéter con extremo distal en vena braquiocefálica izquierda. Esqueleto torácico sin lesiones destructivas.
IMPRESIÓN: Nódulos pulmonares bilaterales estables en tamaño.